Hallazgos:
Dilatación de la aorta ascendente con un diámetro máximo de 44 mm. El resto de la aorta torácica y abdominal de calibre conservado. Placas de ateroma principalmente en el cayado, descendente y aorta abdominal. Válvula aórtica tricúspide con gruesas calcificaciones y limitación de su apertura (índice de calcio 3200 unidades Agatston). La medidas de la aorta son las siguientes: Anillo valvular: 28 x 20 mm (perímetro: 75 mm., área: 413 mm²). Región sinusal: 38 mm (diámetro máximo). Unión sino tubular: 32 mm. Ascendente: 44 mm. Cayado: 30 mm. Descendente: 25 mm. Suprarrenal: 22 mm. Infrarrenal: 16 mm. Ilíaca derecha: 11 mm. Ilíaca izquierda. 9 mm. Femoral derecha: 7 mm. Femoral izquierda. 6,6 mm. La distancia desde el anillo valvular a la coronaria izquierda es de 16 mm y a la derecha 18 mm. Troncos supraaórticos y arterias abdominales permeables, de calibre conservado. Aterosclerosis de arterias coronarias. Hipertrofia ventricular izquierda difusa. Arteria pulmonar de calibre conservado. Linfonodos hiliares y mediastínicos sin alteraciones. Tráquea y bronquios permeables. Atelectasias basales bilaterales. No se observan focos de condensación o nódulos mayores de 5 mm. Hígado de tamaño normal, sin lesiones focales. Vesícula distendida con pequeñas imágenes densas que puede ser corresponden a cálculos. Vía biliar de calibre normal. Páncreas, bazo y glándulas suprarrenales normales. Riñones de tamaño normal, sin lesiones. Vejiga distendida, sin imágenes patológicas. Próstata aumentada de volumen. No se observan adenopatías retroperitoneales o pelvianas. En el tubo digestivo no se observan engrosamientos parietales o dilatación. Cambios degenerativos de columna.

Impresión diagnóstica:
Estenosis valvular aórtica. Hipertrofia ventricular izquierda. Leve dilatación de aorta ascendente. Aterosclerosis aórtica.